TC de tórax

Hallazgos:
Ascenso de la cúpula frénica derecha. Árbol traqueo-bronquial principal permeable. Pulmones sin imágenes de condensación ni nódulos sospechosos. Atelectasias segmentarias basales anteriores y laterales del LID y del LM y subsegmentarias en la língula, lóbulo superior derecho y LII. Leve derrame pleural derecho. Corazón de tamaño normal, sin derrame pericárdico. Calcificaciones del plano valvular aórtico. Grandes vasos mediastínicos de trayecto normal. Tronco de la arteria pulmonar de 30 mm. Escasa ateromatosis aórtica. No se observan linfonodos mediastínicos ni axilares aumentados de tamaño. Linfonodo levemente aumentado de tamaño de 6 mm en cadena mamaria interna izquierda (imagen 63, serie 2). Esqueleto torácico sin lesiones infiltrativas ni traumáticas. Leves cambios degenerativos de la columna dorsal. Edema de las partes blandas del hemitórax derecho. Pequeña hernia hiatal por deslizamiento.

Impresión:
Leve derrame pleural derecho. Atelectasias bilaterales. Ateromatosis aórtica. Pequeña adenopatía en cadena mamaria interna izquierda, inespecífica. Hernia hiatal.